Tomografía computada de tórax
Descripción de hallazgos: Vía aérea central permeable. Parénquima pulmonar parcialmente insuflado, presentando escasa opacidades pleuroparenquimatosas en ambos vértices de aspecto residual. No se evidencian nódulos pulmonares sospechosos. Corazón y vasos mediastínicos de calibre normal, moderado ateroma aórtico y coronario con placas calcificadas, aorta descendente y tortuosa. Incidentalmente se observa origen anómalo de arteria coronaria derecha desde el seno izquierdo. Arteria pulmonar de calibre normal. No hay adenopatías hiliares ni mediastínicas. No hay derrames pleural, ni pericárdico.
Impresión: Control de neoplasia renal, no muestra evidencias de diseminación torácica. Ateromatosis aórtica y coronaria. Anomalia coronaria.